Descripción de hallazgos:
Árbol traqueo bronquial principal permeable. No se observa imágenes de condensación. Enfisemas centrolobulillar y paraseptal en ambos lóbulos superiores, sin variaciones. No hay cambios en las opacidades nodulares del segmento lingular inferior (imagen 169), del segmento anterior del LSD (imagen 121) ni las ubicadas en el LSI (imágenes 112 y 147). Tampoco han variado el retículo intralobulillar ni las opacidades lineales irregulares periféricas de ambos lóbulos inferiores. No han aparecido nuevos nódulos. Corazón de tamaño normal. Grandes vasos mediastínicos de calibre y trayecto normales. Ateromatosis calcificada de arterias coronarias. No se observa linfonodos mediastínicos aumentados de tamaño. Esqueleto torácico sin lesiones destructivas ni infiltrativas evidentes. Reservorio de quimioterapia pectoral derecho, con catéter venoso yugular con extremo distal en vena cava superior. Dilatación del esófago torácico distal, sin cambios.

Impresión:
Pequeños nódulos pulmonares bilaterales, sin cambios. Enfisema pulmonar y signos compromiso intersticial inicial, sin cambios evolutivos significativos. Ateromatosis coronaria.